Tomografía computada de tórax
Hallazgos: Dilatación traqueal y bronquiectasis bilaterales sin cambios significativos. Han disminuido significativamente las imágenes de bronquiolitis infecciosa y han regresado los focos de condensación visualizados en estudio anterior. Persisten en este control numerosas opacidades peribronquiales y con morfología de árbol en brote principalmente en las regiones medias e inferiores. No se observa derrame pleural. Grandes vasos de trayecto y calibre normal. Arterio-esclerosis coronaria. Linfonodos mediastínicos e hiliares derechos calcificados. Linfonodos paratraqueales levemente aumentados de tamaño. No se observa derrame pericárdico.
Impresión: Bronquiectasias bilaterales. Disminución de los signos de bronquiolitis infecciosa y focos de condensación visualizada en estudio. Persistencia de signos de bronquiolitis infecciosas principalmente en las regiones basales.